INFORME DE TC DE TÓRAX

HALLAZGOS:
Árbol tráqueo-bronquial principal permeable. Grandes vasos mediastínicos de trayecto y calibre normal. Pulmones bien insuflados, sin sombras de condensación ni nódulos. Áreas de reticulo intralobulillar y vidrio esmerilado en parche, de predominio periférico y subpleural, en algunas zonas asociado a bronquiolectasias por tracción. No se observa panal. Respeto de los senos costofrenicos posteriores. Escasos elementos de enfisema. Quiste pulmonar de 22mm en segmento basal posterior del LII No se observa derrame pleural. No se observa linfonodos mediastínicos aumentados de tamaño. Corazón de tamaño normal. Calcificaciones parietales aórticas y coronarias

IMPRESIÓN:
Enfermedad pulmonar difusa con elementos de fibrosis. Puede corresponder a una neumonia intersticial no especifica o a una manifestacion atipica de neumonia intersticial usual. Si existe antecedente de tabaquismo un tercer diagnostico diferencial es la neumonia descamativa. Escaso enfisema pulmonar Ateromatosis calcica aortica y coronaria.